Informe de TC de tórax

Descripción de hallazgos:
Árbol tráqueo-bronquial principal permeable. Focos de condensación periféricos en lóbulo medio y en segmento basal posterior del lóbulo inferior izquierdo. Patrón de atenuación en mosaico pulmonar bilateral, posiblemente inflamatorio. No se observa derrame pleural. Grandes vasos mediastínicos de calibre normal. Elongación aórtica y de troncos supraaórticos. Calcificaciones parietales en aorta y vasos supraaórticos. Corazón de tamaño normal. Calcificaciones en arterias coronarias. No se observa linfonodos mediastínicos aumentados de tamaño; algunos se encuentran calcificados. Pequeña hernia hiatal por deslizamiento. Pequeños nódulos tiroideos bilaterales. Fracturas costales derechas de aspecto antiguo. Extensos cambios degenerativos y algunas fracturas por aplastamiento en columna dorsal.

Impresión:
Pequeños focos de condensación del lóbulo medio y lóbulo inferior izquierdo. Ateromatosis cálcica aórtica, de troncos supraaórticos y coronaria.